TC de tórax
Hallazgos: Árbol tráqueo-bronquial principal permeable. Leve engrosamiento bronquial bilateral. Grandes vasos mediastínicos de trayecto y calibre normal. Pulmones bien insuflados, sin imágenes de condensación ni nódulos. Dos pequeñas opacidades en vidrio esmerilado en el lóbulo superior izquierdo y otra en el lóbulo superior derecho, inespecíficas, posiblemente inflamatorias. Imagen quística aérea de 11mm. en el segmento basal anteromedial del lóbulo inferior izquierdo. No se observa derrame pleural. No se observa linfonodos mediastínicos aumentados de tamaño. Corazón de tamaño normal.
Impresión: Escasas opacidades en vidrio esmerilado de aspecto inflamatorio. Quiste enfisematoso en el lóbulo inferior izquierdo.